TC DE TÓRAX
DESCRIPCIÓN DE HALLAZGOS: Árbol traqueo bronquial principal permeable. Trazas de enfisema. Pequeños focos nodulares de condensación en LII, marginados por halo en vidrio esmerilado, no evidentes en estudio previo. Superficies pleurales y pericardio sin alteraciones. Corazón de tamaño normal. Grandes vasos mediastínicos de trayecto y calibre normales. No se observan linfonodos mediastínicos aumentados de tamaño. Catéter venoso central por vena subclavia derecha, extremo distal en vena cava superior.
IMPRESIÓN DIAGNÓSTICA: Pequeños focos neumónicos en lóbulo inferior izquierdo, aspecto sugerente de infección por hongo angioinvasivo.